Informe de TC de tórax
Hallazgos: Examen limitado por hipo ventilación, en estas condiciones impresiona: El derrame pleural derecho a disminuido la cantidad de líquido, es predominantemente de contenido aéreo, con persistencia de colapso del resto del lóbulo inferior derecho. Engrosamiento pleural y área de vidrio esmerilado de similar cuantía a examen previo. Adenopatías mediastínicas de similares características. El derrame pleural a izquierda a aumentado de tamaño, de moderada cuantía.
Impresión diagnóstica: Control de piotórax derecho con manejo de tubo percutáneo que muestra disminución de contenido líquido en el espacio pleural con persistencia del engrosamiento septal y áreas de vidrio esmerilado. Derrame pleural izquierdo aumentado de tamaño de moderada cuantía.